HALLAZGOS:
Aorta de trayecto y calibre habitual con múltiples placas de ateroma cálcico. Placa de ateroma en el origen de la arteria subclavia izquierda, con estenosis no significativa del lumen. La arteria vertebral izquierda no es visible. No se observan linfonodos mediastínicos aumentados de tamaño. Discreto aumento de tamaño de las camaras cardiacas. Arbol tráqueo bronquial permeable.

IMPRESIÓN DIAGNÓSTICA:
Ateromatosis cálcica de aorta torácica.